Tomografía computada de tórax

Descripción de hallazgos:
Se logra adecuado contraste a nivel de la aorta, arteria pulmonar y ramas segmentarias. No se observan signos de disección, hematoma intramural ni defectos de llene sugerentes de trombos. Arteria pulmonar a nivel de la bifurcación de calibre normal. Cámaras cardiacas de tamaño normal, sin desviación de septo y con relación VD/VI menor a 1. Árbol tráqueo-bronquial principal permeable. Pulmones bien insuflados, sin imágenes de condensación. Nódulo ubicado en el segmento lateral del LID, de 6.5 mm No se observa derrame pleural. No se observa linfonodos mediastínicos aumentados de tamaño. Linfonodo de 10 mm adyacente a la curvatura menor del estómago

Impresión diagnóstica:
Examen sin signos de patología aortica aguda ni tromboembolismo pulmonar. Nódulo pulmonar derecho de naturaleza indeterminada. Adenopatía adyacente a la curvatura menor del estómago. .